Tomografía computada de tórax
Hallazgos: Vía aérea principal permeable. No se observa focos de condensación ni nódulos pulmonares de morfología sospechosa. Bandas atelectásicas en la língula. Grandes vasos mediastínicos permeables y de calibre normal. Corazón de tamaño normal. No se observa derrame pericárdico. Pequeña hernia hiatal por deslizamiento. No se observaron adenopatías. En el mediastino prevascular, por delante de la aorta ascendente, se observa un nódulo redondeado bien delimitado, de 17 mm, con densidad levemente mayor de 20 UH, rodeado por tejido adiposo, sin alteración del tejido circundante, de pared imperceptible, sin nódulos ni calcificaciones. No se observa lesiones óseas de carácter agresivo.
Impresión: Nódulo hipovascular mediastínico anterior, pudiera corresponder a quiste con contenido o a lesión tímica. De estimarse necesario, puede ser de utilidad complementar estudio con RM de mediastino. Pequeña hernia hiatal por deslizamiento.